Hallazgos:
Árbol traqueo-bronquial principal permeable. No se observan imágenes de condensación. Atelectasia subsegmentaria basal izquierda. Nódulo sólido de 14 mm en periferia del segmento basal anterior del LID (imagen 231 SE 1) no visible en estudio previo. Superficies pleurales sin alteraciones. Cardiomegalia. Moderado derrame pericárdico. Dilatación del tronco de la arteria pulmonar, mide 43 mm, de mayor magnitud respecto a examen previo, asociado a dilatación de las venas pulmonares lobares. Estructura vascular venosa de 15 mm de calibre en relación a cisura mayor, que drena el lóbulo superior derecho a la vena cava inferior, sin cambios. Restantes grandes vasos mediastínicos de trayecto y calibre normales. No se observan linfonodos mediastínicos aumentados de tamaño. Esqueleto torácico sin lesiones traumáticas ni infiltrativas evidentes.

Impresión:
Nódulo sólido pulmonar derecho, de naturaleza indeterminada, no visible en estudio previo. Drenaje venoso anómalo superior derecho, sin cambios. . Cardiomegalia y signos de hipertensión arterial pulmonar. Moderado derrame pericardico.